HALLAZGOS: Aorta torácica de calibre y trayecto conservados en todos sus segmentos. Medidas de la aorta: Segmento Medida (mm) Anillo valvular aórtico 28 Porción sinusal 39 Unión sino-tubular 30 Aorta ascendente proximal 30 Aorta ascendente distal 29 Arco aórtico transverso 27 Istmo 27 Aorta descendente 24 Aorta infradiafragmática 20 Aorta a la altura del tronco celíaco 20 Aorta a la altura de la arteria mesentérica superior 21 Tronco de la arteria pulmonar de 26 mm de diámetro. Corazón de tamaño normal. Linfonodos mediastínicos de tamaño normal. Superficies pleurales y pericardio sin alteraciones. Árbol traqueo-bronquial principal permeable. Pulmones adecuadamente insuflados, sin imágenes de condensación ni nódulos. Esqueleto torácico sin lesiones.
IMPRESIÓN DIAGNÓSTICA: Examen sin hallazgos patológicos.